Tomografía computada de tórax

Antecedentes: Obs CA gástrico. Elevado. Traquea y bronquios permeables. Se observan 12 nódulos pulmonares, de hasta 22 mm de diámetro, el mayor de ellos en el LII (imagen 95). Uno de los nódulos en el LII se observa cavitado. No se observan focos de condensación. Bronquiectasias en el segmento anterior del LSD asociado disminución de volumen pulmonar y redistribución vascular. Superficies pleurales normales, sin derrame. Grandes vasos del mediastino de trayecto y calibre conservado. Placas de ateroma en la pared aórtica. Corazón de tamaño normal. Leve cantidad de líquido pericárdico. No se observan linfonodos hiliares o mediastínicos aumentados de tamaño. No se observan adenopatías supraclaviculares y/o axilares. Pequeñas imágenes óseas hipodensas dorsales inferiores inespecíficas.

Impresión diagnóstica:
Nódulos pulmonares bilaterales compatibles con metástasis. Cambios cicatriciales y bronquiectasias aisladas en el LSD.